Hallazgos:
Árbol tráqueo-bronquial principal permeable. Los bronquios de los segmentos anterior del lóbulo superior derecho , lingular e interlobar izquierda, presenta disminución del lumen, por compresión extrínseca dada por adenopatías hiliares agrupadas de hasta 18 mm de diámetro menor a izquierda. Grandes vasos mediastínicos de trayecto y calibre normal. Pulmones bien insuflados, con múltiples nódulos sólidos de hasta 29 mm en segmento apicoposterior del lóbulo superior izquierdo. Moderado derrame pleural bilateral, asociado a condensación de segmentos basales del lóbulo inferior izquierdo. Adenopatía subcarinal de 18 mm de diámetro menor y adenopatía periesofágica. Corazón de tamaño normal. Mínimo derrame pericárdico.

Impresión:
Múltiples nódulos pulmonares compatibles con implantes secundarios. Adenopatías mediastínicas e hiliares. Mínimo derrame pericárdico. Leve a moderado derrame pleural bilateral asociado a condensación atelectásica en los lóbulos inferiores.